TC de tórax

Hallazgos:
Árbol traqueo bronquial principal permeable, con algunas secreciones que se movilizan en adquisiciones post tos. Las condensaciones pulmonares bilaterales han aumentado de tamaño y han aparecido dos focos de relleno alveolar en lóbulo superior derecho. Las opacidades en vidrio esmerilado han disminuido o regresado. Derrame pleural laminar bilateral, de menor cuantía. La aorta ascendente mide 35 mm con placas ateromatosas calcificadas. El tronco de la arteria pulmonar mide 31 mm. Los linfonodos mediastínicos han aumentado de tamaño, por ejemplo uno paraaórtico que medía 7 mm, mide 12 mm. Corazón de tamaño normal. No se observa derrame pericárdico. Calcificaciones de arterias coronarias. En este examen se ha hecho evidente un aplastamiento vertebral parcial en cuerpo de T12 con área focal mixta de predominio esclerótico en su aspecto anterior derecho, que se asocia a leve aumento de densidad de las partes blandas adyacentes. En el examen anterior esta vértebra presenta sólo una leve esclerosis anterior, sin alteración de su morfología.

Impresión:
Enfermedad pulmonar multifocal con aumento de tamaño y aparición de focos de condensación. Regresión parcial de las opacidades en vidrio esmerilado. Leve derrame pleural bilateral, de menor cuantía Aumento de tamaño de adenopatías mediastínicas. Esclerosis y aplastamiento parcial de cuerpo vertebral de T12 que podría corresponder a una lesión en hueso patológico. Se sugiere considerar evaluación con RM de columna.